TC de tórax

Descripción de hallazgos:
Vía aérea principal permeable. Enfisema paraseptal y centroacinar leve. Aparición de múltiples focos en vidrio esmerilado parcheados bilaterales distribución media y superior y predominio periférico y algunos focos pequeños de condensación periféricos en los segmentos anterior del LSD y superior del LII. Leve engrosamiento liso del intersticio axial y periférico bilateral, inespecífico, pudiera ser congestivo. Quistes pulmonares bilaterales de hasta 8 mm, sin cambios. Bandas atelectásicas basales bilaterales. Placas pleurales calcificadas bilaterales en tercios superiores, sin cambios. Derrame pleural laminar bilateral. Corazón de tamaño normal. Ateromatosis coronaria. No se observa derrame pericárdico. Grandes vasos mediastínicos de calibre normal. Ateromatosis aórtica. Persisten las múltiples adenopatías cervicales inferiores, axilares, mediastínicas, hiliares, en cadenas mamarias internas y paracardíacas, de leve mayor tamaño que en estudio previo. Por ejemplo, el linfonodo paratraqueal inferior derecho (imagen 129) que antes medía 12 mm, actualmente mide 15 mm. No se observa lesiones óseas traumáticas ni destructivas. Foco de enostosis en T4, sin cambios. Resto del estudio sin cambios significativos.

Impresión:
Aparición de vidrio esmerilado bilateral de distribución medio-superior y periférica. Entre los diagnósticos diferenciales considerar neumonía eosinófila y etiología inflamatoria-infecciosa (por ej. infección viral). Adenopatías multicompartimentales, de leve mayor tamaño. Derrame pleural laminar bilateral.